TC de tórax

Descripción de hallazgos:
Vía aérea principal permeable. No se observa focos de condensación. Bandas atelectásicas basales izquierdas. Trazas de enfisema centroacinar y foco de enfisema paraseptal en el lóbulo inferior izquierdo. Densidades micronodulares periféricas centrolobulillares, la mayoría de ellas calcificadas, así como también en el lóbulo inferior izquierdo y língula, de aspecto no agresivo. Otras calcificaciones aisladas en los restantes lóbulos pulmonares. No se observa nódulos de morfología sospechosa. No se observa derrame pleural. Adherencia pleural basal anteromedial izquierda. Grandes vasos mediastínicos permeables y de calibre normal, con escasas placas de ateroma parietales aórticas y en troncos supraaórticos parcialmente calcificadas. No hay representación de la vena yugular interna derecha, posiblemente por trombosis crónica. Corazón de tamaño normal. Calcificaciones en arterias coronarias y en planos valvulares mitral y aórtico. No se observa derrame pericárdico. Linfonodos mediastínicos normales. Hernia hiatal por deslizamiento, con fondo gástrico ascendido al tórax. Atrofia la glándula tiroides. Alteración difusa de la densidad ósea, en contexto de nefropatía crónica, con acuñamiento leve y fusión de los cuerpos vertebrales dorsales séptimo y octavo. En la cabeza y la metáfisis humeral derecha se observa una lesión hipodensa que determina leve destrucción de la cortical, que puede corresponder a tumor pardo, en contexto de nefropatía. Hernias diafragmáticas posteriores con contenido adiposo.